Informe de TC de tórax
Hallazgos: Derrame pleural derecho de cuantía importante. Condensación del lóbulo inferior derecho, con colapso de este, posiblemente por atelectasia pasiva secundaria al derrame pleural. Sólo se observa aireado el segmento superior de este lóbulo. Estrcturas vasculares mediastínicas sin alteraciones, salvo algunas placas calcificadas en el arco aortico. No se observa linfonodos mediastínicos aumentados de tamaño. Camaras cardiacas de tamaño normal. Derrame pericardico laminar.